Descripción de hallazgos: Examen técnicamente adecuado, con buena opacificación de la arteria pulmonar y sus ramas. No se observan defectos de llene en el árbol arterial pulmonar compatibles con trombos. Tronco de la arteria pulmonar mide 37 mm de diámetro. Cardiomegalia a expensas de cámaras izquierdas. Relación VD-VI < 1. Ateromatosis cálcica de la aorta y arterias coronarias. No se observan linfonodos mediastínicos aumentados de tamaño. Engrosamiento pleural derecho y adherencia pleurodiafragmatica. Árbol traqueo-bronquial principal permeable. No se observan imágenes de condensación. Se observan dos pequeños nódulos, el mayor de 4 mm en el segmento basal lateral del lóbulo inferior izquierdo (imagen 219). Banda atelectásica basal derecha. Esqueleto torácico sin lesiones traumáticas ni destructivas evidentes. Alambres de esternotomía continuos. Clips quirúrgicos de cirugía de revascularización en mediastino.
Impresión: Examen sin evidencias de tromboembolismo pulmonar. Cardiomegalia. Aumento de calibre del tronco de la arteria pulmonar. Ateromatosis aórtica y de arterias coronarias. Nódulo pulmonar basal izquierdo de aspecto indeterminado.